HALLAZGOS:
Aorta permeable, de trayecto y calibre conservado, sin flap de disección, hematoma intramural ni úlcera penetrante. No se identifica enfermedad ateromatosa significativa. Troncos supraaórticos permeables y de calibre normal. La arteria CD nace de la aorta ascendente proximal, no se observa flujo prácticamente ninguno de sus segmentos. Stent en el tercio distal. La coronaria izquierda de origen normal, se observa contraste de la rama descendente anterior y de la circunfleja proximal, no se observa contraste de la circunfleja hacia distal. Dominancia derecha. Foco hipodenso miocárdico que no realza tras la administración del medio contraste en fases tardía, que compromete los segmentos inferolateral e inferior de los tercios basal y medio del VI, con extensión a los músculos papilares, que impresiona afectar el espesor del miocardio en más de un 50%, desde el subendocardio y que en estudio dinámico se asocia a aquinesia de estos segmentos. Fracción de eyección estimada en 43%. Cámaras cardiacas de tamaño conservado, con relación VD/VI < 1. Pequeño foco de adelgazamiento e hipodensidad septoapical del VI, de aspecto secuelar. Tronco de la arteria pulmonar de 24 mm de diámetro. No se observan defectos de llene en el árbol arterial pulmonar central compatibles con trombos. Superficies pleurales y pericardio sin alteraciones. Árbol traquebronquial principal permeable. Pulmones adecuadamente insuflados, sin imágenes de condensación ni nódulos. No se observa adenopatías. Esqueleto torácico sin lesiones.

IMPRESIÓN DIAGNÓSTICA:
Signos de infarto miocárdico inferolateral medio- basal reciente, con compromiso de músculos papilares, según lo descrito. Oclusión de arteria CD y de circunfleja distal.